HALLAZGOS:
Vía aérea principal permeable. Pequeño traqueocele derecho. El segmento apical del lóbulo superior derecho está suplido por un bronquio traqueal (variante anatómica). No se observa focos de condensación ni nódulos sospechosos. Mínimo enfisema centro lobulillar. No se observan engrosamientos ni derrame pleural. Corazón de tamaño normal. Calcificaciones de las arterias coronarias. Grandes vasos del mediastino de calibre normal. No se observan adenopatías mediastínicas. No se observa lesión ósea destructiva.

IMPRESIÓN DIAGNÓSTICA:
Ateromatosis coronaria.